TC de tórax

Descripción de hallazgos:
Árbol tráqueo-bronquial principal permeable. No se observan focos de condensación. Grandes vasos mediastínicos de trayecto y calibre normal. Persiste extenso enfisema y elementos de fibrosis pulmonar, con signos de progresión respecto a examen previo dado principalmente por el componente enfisematoso. Compromiso enfisematoso centrolobulillar y paraseptal y aparición de bulas predominantemente en ambos lóbulos superiores. Las bulas de mayor tamaño en LSD de 60 mm x 38 mm y en LSI de 55 mm x 16 mm. Ha aparecido un nódulo en el segmento apical del LSD adyacente al mediastino, de 17 mm, de contornos algo lobulados y estructura heterogénea con uso de contraste. Nódulo pulmonar sólido de 12 mm en língula inferior sin cambios. No se observa derrame pleural ni neumotórax. El tronco de la arteria pulmonar mide 33 mm. Corazón aumentado de tamaño a expensas de crecimiento biauricular. Calcificaciones de arterias coronarias. Aorta con calcificaciones parietales predominantemente en arco y aorta descendente, y troncos supraaórticos. Linfonodos mediastínicos bilaterales, algunos aumentados de tamaño: hasta 20 mm en región subcarinal, sin variaciones significativas. Corazón aumentado de tamaño, con crecimiento biauricular. Calcificaciones en arterias coronarias. Hernia hiatal por deslizamiento. Calcificaciones en origen de ambas arterias renales. Disminución difusa de la densidad del parénquima hepático. Dilatación de la vía biliar extrahepática de hasta 14mm a nivel del hilio.

Impresión:
Extenso enfisema asociado a fibrosis pulmonar. Signos de progresión determinado principalmente por los cambios enfisematosos. Aparición de nódulo sólido en el LSD sospechoso de una lesión neoplásica. Nódulo sólido lingular estable en tamaño. Dilatación del tronco de la arteria pulmonar. Linfonodos mediastínicos aumentados de tamaño, sin cambios. Ateromatosis cálcica aórtica, de los troncos supraaórticos y arterias coronarias.